Informe de TC de tórax
Hallazgos: Tráquea y bronquios principales permeables. No se identifican imágenes de condensación. No han aparecido nódulos pulmonares de aspecto sospechoso. Nódulo calcificado de 4 mm en lóbulo superior derecho, benigno, sin cambios (Imagen 121). Superficies pleurales sin alteraciones. Corazón de tamaño normal. No se identifica derrame pericardico. Arteria subclavia derecha aberrante como variante anatómica. Los restantes grandes vasos mediastínicos son de trayecto y calibre conservados. Algunas placas ateromatosas hipodensas en el arco aórtico y aorta descendente. No se observan linfonodos mediastínicos aumentados de tamaño. Esqueleto torácico sin lesiones de aspecto agresivo. Diminución de altura de cuerpo vertebral cervical C6, sin cambios.
Impresión: Examen sin evidencia de diseminación torácica de primario conocido. Leve ateromatosis aórtica.